TC de tórax
Hallazgos: Tubo traqueal a 34 mm de la carina. Dos sondas enterales con extremos en esófago distal y lumen gástrico. Vía venosa subclavia derecha con su extremo en tronco venoso braquiocefálico izquierdo. Ascenso del hemidiafragma derecho. Vía aérea permeable, con secreciones en tráquea y bronquios principales. Atelectasia parcial del lóbulo superior derecho y de los lóbulos inferiores. Leve derrame pleural bilateral. Corazón de tamaño normal. Pericardio sin alteraciones. Grandes vasos mediastínicos de calibre conservado. Tronco de la arteria pulmonar mide 25 mm. Linfonodos subcarinales de hasta 11 mm. Esqueleto óseo sin alteraciones.
Impresión: Atelectasia parcial del lóbulo superior derecho y lóbulos inferiores. Leve derrame pleural bilateral.